TOMOGRAFÍA COMPUTADA DE TÓRAX

HALLAZGOS:
Vía aérea principal permeable. Leve engrosamiento parietal bronquial y dilatación bronquial cilíndrica de los segmentos basales de lóbulos inferiores, lóbulo medio y língula, sin cambios. Leve retículo subpleural inespecífico. Tenue densidad en vidrio esmerilado hacia la base en relación al lóbulo medio y língula, pudiera ser por menor insuflación. Enfisema centroacinar no confluente, de predominio en lóbulos superiores. Bandas atelectásicas en LII y en segmento anterior del LSD. Nódulos pulmonares bilaterales con patrón de calcificación benigna de hasta 3 mm, sin variación. No se observa derrame pleural ni neumotórax. Corazón de tamaño normal. Calcificaciones en vasos coronarios. No se identifica derrame pericárdico. Aumento de calibre del tronco de la arteria pulmonar, mide 36 mm. Aorta elongada con algunas calcificaciones parietales. La aorta ascendente mide 41 mm, sin cambios significativos. No se observan linfonodos mediastínicos aumentados de tamaño. Aumento de la cifosis dorsal, esclerosis del aspecto anteroinferior y anterosuperior de los cuerpos vertebrales de T8 y de T9 respectivamente.

IMPRESIÓN:
Bronquiectasias basales bilaterales, sin cambios. Aumento de calibre del tronco de la arteria pulmonar , lo que puede estar en contexto de hipertensión pulmonar. Leve dilatación de aorta ascendente. Enfisema pulmonar centroacinar leve. Ateromatosis aortocoronaria.